Informe de TC de tórax

Hallazgos:
Árbol tráqueo-bronquial principal permeable. Tubo traqueal en situación baja, a 11 mm de la carina. Pulmones hipo insuflados, condensación del LII y de segmentos basales del LID. No se observan nódulos sospechosos. No se observa derrame pleural. Linfonodos mediastínicos de tamaño normal. Grandes vasos mediastínicos de trayecto y calibre normal. Corazón de tamaño normal. Pericardio sin alteraciones. No se observan lesiones oseas trauamticas ni destructivas.

Impresión:
Condensaciónes del LII y de segmentos basales del LID, que pueden estar en contexto de diagnostico de referencia.